Hallazgos:
Árbol tráqueo-bronquial principal permeable. Grandes vasos mediastínicos de trayecto y calibre normal. Pulmones bien insuflados, sin sombras de condensación ni nódulos. Algunas burbujas aéreas en el espacio pleural hacia el aspecto más medial del receso costofrénico posterior izquierdo. No se observa derrame pleural. No se evidencian lesiones óseas a este nivel. No se observa linfonodos mediastínicos aumentados de tamaño. Corazón de tamaño normal, no se observa derrame pericardico.

Impresión:
Minimo neumotórax laminar posteroinferior basal izquierdo.